Informe de TC de tórax

Hallazgos:
Reservorio subcutáneo en pared torácica superior izquierda con extremo del catéter en ubicación extra vascular en el tejido blando periarticular de la cleidoesternal derecha. Tráquea y bronquios principales permeables. Escaso foco de consolidación parenquimatosa comprometiendo segmentos basales de ambos lóbulos inferiores, y posterior del LSD, de distribución peribronquial, sin cavitación asociada. En relación al estudio previo disponible (tomografía 6 de julio). Estos focos de condensación han aumentado francamente. Derrame pleural bibasal, sin evidencia de organización. Aorta torácica con ateroma parietal. El segmento ascendente 41 mm. Como variante de la subclavia derecha aberrante de curso gastroesofágico. Pericardio fino y sin derrame.

Impresión:
Extensos focos neumónicos en ambos lóbulos inferiores y LSD, no evidentes en estudio previo. Catéter del reservorio subcutáneo en situación extra vascular. Derrame pleural bilateral. Ateroma de la aorta torácica.